TC de tórax

Hallazgos:
Corazón aumentado de tamaño a expensas de las aurículas. En la orejuela izquierda se observa un pequeño defecto de llene, que persiste en los cortes tardíos, compatible con un trombos. Aorta torácica de trayecto y calibre conservado. Placas de ateromas en la pared aórtica distribuidas principalmente en el cayado y aorta descendente. Circulación pulmonar conservada. Leve cantidad de líquido pericárdico. Linfonodos hiliares y mediastínicos de tamaño normal. Las medidas de la aorta son las siguientes: - Anillo valvular: 26 mm. - Región sinusal: 35 mm. - Unión sinotubular: 31 mm. - Aorta ascendente: 35 mm. - Cayado aórtico: 28 mm. - Aorta descendente: 27 mm. Troncos supra aórticos permeables. Endoprotesis de aorta abdominal permeable, parcialmente visible. Aneurisma de aorta abdominal. Parénquima pulmonar de estructura conservada, sin focos de condensación ni nódulos sospechoso. No se observa derrame pleural.

Impresión:
Cardiomegalia. Pequeño trombo en la orejuela izquierda. Arteriosclerosis aórtica y coronaria. Endoprotesis de aorta abdominal parcialmente visible.